Informe de TC de tórax
Descripción de hallazgos: Árbol tráqueo-bronquial principal permeable. Grandes vasos mediastínicos de trayecto y calibre normal. Pulmones bien insuflados, sin imágenes de condensación. Nódulo sólido de 7mm en lóbulo superior derecho, de contornos irregulares y algunas imágenes de broncograma aéreo en su interior. Quiste con contenido aéreo de 7mm en el segmento superior del lóbulo inferior izquierdo. Opacidad focal en vidrio esmerilado de 8 mm en segmento superior del LII. Nódulo de 2 mm en el segmento posterior del lóbulo inferior derecho y en el segmento superior del lóbulo inferior izquierdo. Todas estas imágenes no presentan cambios respecto a estudio previo. No se observa derrame pleural. No se observa linfonodos mediastínicos aumentados de tamaño. Corazón de tamaño normal.
Impresión: Nódulo sólido derecho con broncograma aéreo sospechoso de lesión neoplásica. Nódulos pulmonares de naturaleza indeterminada sin cambios.